INFORME DE TC DE TÓRAX

HALLAZGOS:
Vía aérea principal permeable. Engrosamiento parietal bronquial difuso. La masa pulmonar cavitada del lóbulo inferior izquierdo ha disminuido de tamaño, mide 30 mm en su diámetro mayor versus 55 mm en examen previo. También ha disminuido significativamente de tamaño del nódulo subpleural apicoposterior del lóbulo superior izquierdo, correspondiendo a unan opacidad plana de 15 mm versus 21 mm en el previo. Se han resuelto los focos de relleno alveolar perihiliares derechos. Ha disminuido el engrosamiento septal nodular bilateral pero ha aparecido extenso vidrio esmerilado difuso. Ha aparecido un nódulo pulmonar sólido de 7 mm en el segmento anterior del lóbulo superior derecho (imagen 165). Derrame pleural laminar bilateral, menor que en examen previo. También han disminuido significativamente de tamaño las adenopatías axilares, cervicales inferiores, mediastínicas e hiliares, a modo de ejemplo, una adenopatía paratraqueal inferior derecha que medía 28 mm ahora mide 20 mm y el conglomerado adenopático subcarinal ha disminuido de 46 a 27 mm, sin embargo, este último mantiene los signos de invasión del esófago medio. Corazón de tamaño conservado, sin derrame pericárdico. Disminución de calibre de la vena yugular interna derecha. Reservorio hemitórax derecho, con extremo distal de catéter en vena cava superior. Artrodesis en columna dorsal media, ha disminuido de tamaño del componente de partes blandas de la lesión osteolítica del cuerpo vertebral T8. Resto del estudio sin cambios significativos.

IMPRESIÓN DIAGNÓSTICA:
Significativa disminución de tamaño de la masa pulmonar izquierda, del nódulo del lóbulo superior izquierdo, de las adenopatías multicompartimentales, los signos de linfangitis y del componente de partes blandas de la lesión vertebral dorsal. Aparición de pequeño nódulo sólido en el lóbulo superior derecho. Derrame pleural laminar bilateral. Signos de trombosis venosa crónica yugular interna derecha. Aparición de vidrio esmerilado difuso bilateral, inespecífico. Considerar toxicidad por drogas.